TOMOGRAFÍA COMPUTADA DE TÓRAX

HALLAZGOS:
Árbol traqueo-bronquial principal permeable. Traqueocele postero-superior derecho. Escasas imágenes de impactación mucosa bronquial. Tenues opacidad nodulares centrolobulillares en lóbulos superiores compatible con bronquiolitis respiratoria. Nódulos subpleurales en segmento lateral de lóbulo medio y uno en segmento superior de lóbulo inferior derecho, con características de linfonodo. Corazón de tamaño normal. Grandes vasos mediastínicos de calibre y trayecto conservados. No se observa linfonodos mediastínicos mayores a 10 mm. No se identifican lesiones óseas traumáticas ni infiltrativas en esqueleto torácico.

IMPRESIÓN:
Sin hallazgos patológicos significativos.